Hallazgos:
Aorta de calibre y trayecto normal. No se observa imagen de disección o hematoma intramural. Arbol tráqueo bronquial principal permeable. No se observa linfonodos mediastínicos aumentados de tamaño. Cámaras cardíacas de tamaño normal. No se observa derrame pleural. No se observa derrame pericárdico.